Tomografía computada de tórax
Hallazgos: Tráquea y bronquios de calibre normal, permeables. Nódulo de 5 mm en lóbulo superior derecho (imagen 58) que en estudio previo medía 2 mm, ha aparecido una cavitación central. Nódulo de 6 mm en lóbulo inferior derecho con pequeña cavitación central (imagen 181) que en estudio previo medía 5 mm. Nódulos de 3 mm en lóbulo inferior derecho (imagen 171) y lóbulo inferior izquierdo (imagen 157) que en estudio previo medía aproximadamente 1 mm. Nódulo de 3 mm en lóbulo superior izquierdo (imagen 78) sin cambios. No hay evidencias de derrame pleural. Corazón de tamaño y configuración normales. Arteria pulmonar de calibre normal. Aorta calibre y trayecto normales. Troncos vasculares supraaórticos de calibres conservados. No se han agregado adenopatías en el mediastino. No se identifica lesiones óseas.
Impresión: Leve incremento de tamaño y cavitación de algunos nódulos pulmonares respecto del control previo.